TC DE TÓRAX
DESCRIPCIÓN DE HALLAZGOS: Tráquea y bronquios principales permeables. Se observa que los bronquios basales del lóbulo inferior derecho no se encuentran permeables, lo que se asocia a extensa opacidad homogénea de este lóbulo y discreto aumento de volumen, por lo que probablemente estén ocupados por secreciones. Múltiples opacidades parenquimatosas pulmonares en “vidrio esmerilado” de distribución difusa, predominantemente centro-lobulillar. Focos de condensación asociados a disminución de volumen en el lóbulo inferior izquierdo, con bronquios permeables. Derrame pleural izquierdo, de leve cuantía. En mediastino se visualiza múltiples linfonodos en ubicación pretraqueal inferior y en ventana aorto-pulmonar, miden hasta 8 mm de diámetro menor. Vías venas centrales derecha e izquierda, ambas con extremo distal a nivel de la vena cava superior. Sonda enteral por esófago torácico con extremo distal dirigido al abdomen. Tubo pleural derecho, con su extremo distal en ubicación posterior y superior. Tubo traqueal bien posicionado. Mínimo residuo de neumotórax derecho hacia anterior. Corazón de tamaño normal. No observo derrame pericárdico. En los cortes que incluyen abdomen se visualiza leve ascitis perihepática.
IMPRESIÓN: Extensa opacificación de lúmenes bronquiales en el lóbulo inferior derecho, podría estar en el contexto del diagnóstico de referencia de neumonía aspirativa. Las opacidades difusas en ambos campos pulmonares pudieran ser secundarias a infección por germen oportunista. Leve derrame pleural izquierdo. Mínimo neumotórax residual derecho. Leve ascitis perihepática visible en los cortes incluidos en abdomen.